TOMOGRAFÍA COMPUTADA DE TÓRAX
ANTECEDENTES: Síndrome febril sin foco. Enfermedad de Crohn en tratamiento biológico. Parvovirus B19.
HALLAZGOS: Tráquea y bronquios permeables. No se observan focos de condensación o derrame pleural. Aorta torácica y arteria pulmonar de calibre conservado. Corazón de tamaño normal. Linfonodos mediastínicos e hiliares sin alteraciones. Esófago de grosor conservado. Estructura ósea sin lesiones destructivas o infiltrativas.
IMPRESIÓN: Examen sin hallazgos sugerentes de un compromiso infeccioso en el tórax.